Informe de TC de tórax
Hallazgos: Adecuada opacificación de la arteria pulmonar y de sus ramas, sin identificarse defectos de llenado. Tronco pulmonar mide 34 mm de diámetro. Corazón aumentado de tamaño a expensas de dilatación biauricular y del VD. Calcificaciones coronarias. Pericardio fino. Aorta de calibre normal, con extensas placas ateromatosas calcificadas y no calcificadas, algunas de estas últimas con superficie irregular. También hay compromiso ateromatoso de los vasos supraaórticos. Arteria subclavia derecha aberrante, como variante anatómica Tráquea y bronquios principales permeables. Engrosamiento bronquial difuso. Engrosamiento septal liso. Vidrio esmerilado difusos de los lóbulos superiores, media y segmentos superiores de los lóbulos inferiores. Nódulo subsólido espiculado de 7 mm en el segmento anterior del lóbulo superior derecho (imagen 128, serie 3). Atelectasias pasivas parciales de los lóbulos inferiores. Derrame pleural bilateral de moderada cuantía a derecha y leve a izquierda. No se observan linfonodos aumentado de tamaño. Acuñamiento de cuerpos vertebrales de T7 y T12. Colecistolitiasis.
Impresión: Sin hallazgos de tromboembolismo pulmonar. Vidrio esmerilado difuso en contexto de moderada congestión pulmonar. Derrame pleural bilateral, moderado derecho y leve izquierda, asociado a atelectasias parciales de los lóbulos inferiores. Cardiomegalia. Dilatación de la arteria pulmonar. Nódulo subsólido del segmento anterior de lóbulo superior derecho de naturaleza indeterminada. Se sugiere controlar una vez resuelto el cuadro agudo. Ateromatosis aortocoronaria y de vasos supraaórticos. Acuñamiento vertebral de T7 y T12. Colecistolitiasis.